Tomografía computada de tórax
Hallazgos: Árbol traqueo-bronquial principal permeable. Pulmones adecuadamente insuflados, sin imágenes de condensación. Persisten sin cambios los nódulos visualizados en el estudio previo, de 3 mm en segmento ápico-posterior del LSI (imagen 42), dos en el segmento anterior del LSD (imagen 110), en el segmento superior del LID (imagen 125), dos sólidos de 5 mm ubicados en el segmento medial del LM (imágenes 177 y 193) y en el segmento basal lateral del LID (imagen 220) y otro subpleural de 5 mm en el segmento basal posterior del LID (187). Pequeño quiste aéreo en el lóbulo superior derecho, inespecífico y sin cambios. Superficies pleurales y pericardio sin alteraciones. Corazón de tamaño normal. Grandes vasos mediastínicos de trayecto y calibre normales. No se observa linfonodos mediastínicos aumentados de tamaño. No se visualiza lesiones óseas infiltrativas. Cambios postquirúrgicos en partes blandas de región paravertebral dorsolumbar izquierda.
Impresión: Nódulos pulmonares bilaterales, que no presentan cambios respecto al estudio previo.